Informe de TC de tórax

Hallazgos:
Adecuado contraste de arteria pulmonar y ramas principales. No se observa defectos de llene sugerentes de trombos. El tronco de la arteria pulmonar mide 33 mm. Corazón aumentado de tamaño, con crecimiento de las cavidades derechas. Calcificaciones en arterias coronarias. Aorta y tronco supraaórticos elongados, con placas de ateroma mixtas parietales. Algunos linfonodos mediastínicos menores de 10 mm. Tráquea y bronquios fuentes permeables, con abundantes secreciones en el lumen. Engrosamiento de las paredes bronquiales bilateral. Fenómenos de impactación mucosa en la vía aérea distal. Atelectasia cicatricial parcial del lóbulo superior izquierdo. No se observa focos de condensación. Enfisema paraseptal y centrolobulillar bilateral. Algunas bronquiolectasias por tracción y panalización basal mayor a izquierda. No se observa derrame pleural ni neumotórax. Hernia diafragmática posterior derecha con contenido adiposo. Imágenes hipodensa renales derechas, posiblemente quistes. Calcificación de 7 mm en el seno renal derecho. Fracturas costales de aspecto antiguo derechas. Múltiples aplastamientos vertebrales dorsales asociado a esclerosis de los cuerpos vertebrales e hipercifosis.

Impresión:
Examen sin evidencias de tromboembolía pulmonar. Aumento de calibre del tronco de la arteria pulmonar, que pudiera traducir hipertensión pulmonar. Cardiomegalia con crecimiento de cavidades derechas. Enfisema pulmonar asociado a fibrosis. Atelectasia parcial del lóbulo superior izquierdo, de aspecto cicatricial. Ateromatosis cálcica aórtica, de troncos supraaórticos y de arterias coronarias.